Tomografía computada de tórax

Hallazgos:
Árbol traqueobronquial principal permeable. Vidrio esmerilado periférico pulmonar bilateral que compromete todos los lóbulos, mayor hacia las bases, donde se acompaña de algunas bandas parenquimatosas e imágenes reticulares, sin focos de condensación ni dilatación bronquial significativas, este compromiso de ha disminuido significativamente respecto a radiografía previa. No se observa nódulos de aspecto sospechoso. Superficies pleurales y pericardio sin alteraciones. Corazón de tamaño normal. Grandes vasos mediastínicos de calibre conservado. Ateromatosis aortica y de la arteria coronaria DA. No se observan linfonodos mediastínicos aumentados de tamaño. No se observan lesiones de aspecto agresivo en el esqueleto torácico. .

Impresión diagnóstica:
Neumonía multifocal con patrón altamente sugerente de Covid 19, de significativa menor extensión que en examen previo. Ateromatosis aórtica y coronaria.